TC de tórax

Descripción de hallazgos:
Árbol traqueo-bronquial principal permeable. Pulmones adecuadamente insuflados, sin imágenes de condensación. Nódulo sólido de 3 mm en segmento medial del lóbulo medio, sin cambios significativos. No se observan nuevas lesiones. Enfisema centrolobulillar apical izquierdo, sin cambios. Superficies pleurales y pericardio sin alteraciones. Corazón de tamaño normal. Grandes vasos mediastínicos de trayecto y calibre normales. Aorta con placas hipodensas y algunas calcificaciones parietales. Catéter con reservorio en región pectoral derecha y extremo distal en vena cava superior. No se observa linfonodos mediastínicos aumentados de tamaño. Espondilosis dorsal sin cambios significativos. No se observan lesiones óseas de aspecto agresivo.

Impresión:
Nódulo en segmento medial del lóbulo medio, sin cambios. Ateromatosis aórtica.